TC de tórax
Hallazgos: Arbol tráqueo bronquial permeable. No hay focos de condensación. Nódulo sólido de 6 mm. en lóbulo inferior derecho en el segmento basal lateral. Nódulo subpleural en el segmento lateral de lóbulo medio que mide 5 mm. No hay derrame pleural. Calcificación pleural izquierda aislada. Grandes vasos mediastínicos de calibre y trayecto normal. Aorta ascendente mide 30 mm. , aorta descendente 23 mm., tronco de la arteria pulmonar 24 mm. Presenta calcificaciones parietales en aorta descendente. Corazón de tamaño normal. Leve derrame pericárdico. Linfonodos mediastínicos no se observan aumentados de tamaño. Esqueleto óseo sin lesiones destructivas.
Impresión: Pequeños nódulos pulmonares derechos de naturaleza indeterminada. Leve derrame pericárdico. Ateromatosis aórtica.